Tomografía computada de tórax
Descripción de hallazgos: Masa pulmonar derecha de LS, en situación paramediastínica, de contornos irregulares, con algunas calcificaciones en su espesor y con realce heterogéneo con el uso de contraste. La lesión descrita mide aproximadamente 97 x 53 x 80 mm en sus diámetros longitudinal, transverso y anteroposterior respectivamente (a la altura de cuerpos vertebrales de T2 - T6), y se ubica 7 mm inferior a la arteria subclavia derecha y sobre la arteria para LSD. Se asocia a leve engrosamiento septal, vidrio esmerilado y retracción del parénquima adyacente. La lesión engloba la rama de la arteria pulmonar para el LSD e invade el mediastino medio contactando la tráquea, sin identificar un plano de clivaje definido con esta. Adenopatías paratraqueales superiores e inferiores bilaterales, prevasculares, subaórticas, subcarinales e hiliares ipsilaterales, sin variaciones. Árbol traqueo-bronquial principal permeable. Engrosamiento bronquial difuso, mayor en lóbulos superiores. Enfisema pulmonar predominantemente paraseptal moderado, mayor en lóbulos superiores. Bandas ateletásicas bibasales. No se observa derrame pleural. Leve derrame pericárdico. Corazón de tamaño normal. Se mantiene dilatación y contenido hipodenso endoluminal del segmento supracarinal de la vena ácigos, compatible con trombo. No hay representación de su cayado. Ateromatosis calcificada en arco y porción descendente de la aorta, arteria subclavia y troncobraquiocefálico derechos, sin cambios. Venas yugulares internas derecha e izquierda permeables. Esqueleto torácico sin lesiones de aspecto agresivo. Sonda enteral con extremo distal en cuerpo gástrico.
Impresión diagnóstica: Masa pulmonar derecha con invasión mediastínica, asociada a adenopatías hiliares y mediastínicas bilaterales. Trombosis del cayado de la vena ácigos, en relación a la invasión tumoral del mediastino. Enfisema pulmonar moderado.